HALLAZGOS: Árbol traqueo-bronquial principal permeable. Pulmones adecuadamente insuflados, sin imágenes de condensación ni nódulos. Superficies pleurales y pericardio sin alteraciones. Corazón de tamaño normal. Grandes vasos mediastínicos de trayecto y calibre normales. Tronco de la arteria pulmonar de 26 mm de diámetro. No se observan linfonodos mediastínicos aumentados de tamaño. Esqueleto torácico sin lesiones destructivas. Nòdulo del lóbulo tiroideo izquierdo.
IMPRESIÓN DIAGNÓSTICA: Nòdulo del lóbulo tiroideo izquierdo, se sugiere evaluar ecográficamente. Resto del examen sin hallazgos de significado patológico.